Tomografía computada de tórax
Hallazgos: Se logra buena opacificación de la arteria pulmonar y sus ramas principales. Defectos de llene lineales excéntricos en la rama arterial para el lóbulo inferior izquierdo y en las ramas para sus segmentos superior y basal lateral, sin dilatación significativa de los vasos comprometidos. No se identifican otro defectos de llene categóricos en el árbol arterial pulmonar que sugieran trombos. Tronco de la arteria pulmonar de 27 mm de diámetro. Cámaras cardiacas de tamaño conservado, con relación VD/VI < 1. Grandes vasos mediastínicos de calibre y trayecto normales, con leve ateromatosis aórtica y de troncos supraaórticos. No se observa linfonodos mediastínicos aumentados de tamaño. En situación paracardíaca derecha se identifica la presencia de una lesión masiforme con tenue realce con el uso de contraste en fase portal (29 UH), de contornos lobulados y que mide en su conjunto 23 x 73mm en sus ejes axiales principales. Al comparar con tomografía del 2014, en esta localización se observaba la presencia de adenopatías. Leve derrame pleural derecho. Pericardio sin alteraciones. Árbol traqueo-bronquial principal permeable. Pulmones sin imágenes de condensación. Pequeño nódulo sólido de 4 mm en el segmento basal posterior del lóbulo inferior derecho (imagen 161). Atelectasia parcial de segmentos basales posteriores derechos. Mínimo enfisema centrolobulillar. Esqueleto torácico sin lesiones destructivas ni infiltrativas evidentes.
Impresión diagnóstica: Defectos de llene arteriales pulmonares en los segmentos descritos, cuyo aspecto sugiere cronicidad, sin signos sobrecarga ventricular derecha. Pequeño nódulo pulmonar derecho, indeterminado. Leve derrame pleural. Lesión masiforme mediastínica anterior paracardíaca derecha de naturaleza indeterminada. Puede corresponder a conglomerado de adenopatías.